Hallazgos. Dilatación de la raíz aórtica, sin un flap de disección ni hematomas murales. Leve ateromatosis cálcica en cayado aórtico y aorta descendente. Placa hipodensa de alto riesgo que mide 4 mm de la aorta descendente. No se observan placas de ateroma calcificadas en aorta ascendente distal. Válvula aórtica tricúspide, con calcificación del velo anterior y score de calcio de 419 UA. Falta de coaptación central valvular con área medida de 0,3 cm2. La medida de la aorta hacia la siguiente: Raíz aórtica 33 x 24 mm Senos de Valsalva 58 mm Unión sino tubular 55 x 50 mm Aorta tubular ascendente 45 x 41 mm Aorta ascendente distal 38 x 36 mm cayado aórtico 29 x 28 mm istmo 27 x 26 mm aorta descendente proximal 30 x 29 mm Aorta descendente supradiafragmática 28 x 27 mm Corazón aumentado de tamaño. VI con diámetro fin de diástole de 6,1 cm. Espesor miocárdico septal de 12 mm y posterolateral de 9 mm medido en tres cámaras. Diámetro sistólico ventricular izquierdo de 4. 9 cm. La aurícula izquierda mide a un 32 cm². Importante ateromatosis cálcica en arterias coronarias. Arteria pulmonar mide 24 mm. Troncos vasculares supraaórticos permeables. Tráquea y bronquios de calibre normal, permeables. Retículo periférico subpleural difuso, mayor en ambas bases pulmonares. Algunas bronquiectasias bibasales. No se identifican áreas de condensación. No se identifican adenopatías en mediastino. No se observan lesiones óseas destructivas. Cambio degenerativo de la columna dorsal. Signos de osteodistrofia renal.

Impresión:
Dilatación de la raíz aórtica con diámetro máximo 58 mm, dilatación de aorta ascendente hasta 45 mm. Leve esclerosis cálcica valvular aórtica. Cardiomegalia a expensas de dilatación ventricular izquierda. Ateromatosis aortocoronaria. Placa de alto riesgo en aorta torácica descendente. Enfermedad pulmonar intersticial difusa con discretas áreas de fibrosis. Patrón de probable UIP. Leve dilatación de la arteria pulmonar, que puede traducir hipertensión pulmonar.